Tomografía computada de tórax
Descripción de hallazgos: Árbol traqueo-bronquial principal permeable. Pulmones sin imágenes de condensación, con pequeño nódulo de 4 mm en segmento basal posterior derecho. Superficies pleurales y pericardio sin alteraciones. Corazón de tamaño normal. Grandes vasos mediastínicos de trayecto y calibre normales, con placas ateromatosas calcificadas aorto-coronarias, sin compromiso de la raíz aórtica ni aorta ascendente. No se observan linfonodos mediastínicos aumentados de tamaño. Esqueleto torácico sin lesiones.
Impresión: Pequeño nódulo pulmonar basal derecho, de naturaleza indeterminada. Ateromatosis aorto-coronaria.